Informe de TC de tórax
Hallazgos: Árbol tráqueo-bronquial principal permeable. Pulmones bien insuflados, sin imágenes de condensación ni nódulos. No se observan adenopatías mediastínicas, las que impresionan sin variaciones significativas respecto a examen previo. Grandes vasos mediastínicos de trayecto y calibre normales. Corazón de tamaño normal. No se observa derrame pleural. Sin evidencias de lesiones óseas.
Impresión: Examen sin hallazgos sugerentes de diseminación secundaria en el tórax.